Hallazgos: Artefacto de movimiento lo que limita la exploración de ambas bases pulmonares. Adecuado realce del tronco de la arteria pulmonar, el cual se observa aumentado de calibre hasta 32 mm de diámetro transverso. Sus ramas lobares derecha e izquierda de calibre conservado, sin imágenes endoluminales sugerentes de trombo. Aorta y vasos supraaórticos de calibre conservado y permeables Cavidades cardiacas dilatadas en forma global. No se observa derrame pericardico. Parénquima pulmonar de adecuada transparencia, con atelectasia del segmento medial del lóbulo medio. No se observa condensaciones No se observa derrame pleural ni neumotórax.
Impresión: Examen sin evidencias de tromboembolismo pulmonar actual. Aumento de calibre del tronco de arteria pulmonar que pudiera estar en el contexto de hipertensión pulmonar. Dilatación global de las cavidades cardiacas, compatible con miocardiopatía dilatada.